Tomografía computada de tórax

Descripción de hallazgos:
Examen técnicamente adecuado, con buena opacificación de arteria pulmonar y sus ramas. No se observan defectos de llene en el árbol arterial pulmonar compatible con trombos. Tronco de la arteria pulmonar de 31 mm de diámetro, sin cambios. Cámaras cardíacas de tamaño conservado, con relación VD/ VI < 1. Ateromatosis coronaria. Grandes vasos mediastínicos de calibre normal, con arteria subclavia derecha aberrante como variante la normalidad. Ateromatosis aorto-coronaria y de los vasos supraaórticos sin variación. Superficies pleurales y pericardio sin alteraciones. Árbol traqueo-bronquial principal permeable. Enfisema centroacinar y paraseptal bilateral, más acentuado a derecha sin cambios. Persisten las múltiples opacidades en vidrio esmerilado de distribución periférica y hacia posterior de similar extensión, con aumento de su densidad y de su componente condensante que predomina hacia las bases. Pequeña hernia hiatal sin cambios. Resto del estudio sin nuevos hallazgos que consignar.

Impresión:
Examen sin evidencias de tromboembolismo pulmonar. Aumento de la densidad de las opacidades en vidrio esmerilado y de su componente condensante, hallazgos esperables en la evolución de neumonía por COVID-19. Resto sin modificaciones significativas.